Informe de TC de tórax

Descripción de hallazgos:
Reemplazo valvular aórtico y protésis de aorta ascendente. Flap de disección desde la anastomosis en el arco aortico hasta la arteria iliaca primitiva izquierda proximal. A nivel del arco, el flap de disección se prolonga en el tronco arterial braquiocefálico derecho y en la arteria subclavia izquierda. El arco aortico proximal y distal miden 3,2 cm. La aorta descendente proximal mide 5,3 cm (lumen falso 4 cm, lumen verdadero 1,3 cm) La aorta descendente distal mide 4 cm (lumen falso 3,5 cm, lumen verdadero 5mm). El lumen falso se observa permeable, sin trombos en toda su extensión. Los cortes tardíos muestran un vaciado más lento del falso lumen. A nivel de las arterias renales se observa un puntos de reentrada relativamente amplio y otro puntiforme más caudal. Desde el lumen verdadero emerge el tronco celíaco, la arteria mesentérica superior, la arteria renal derecha y la arteria mesentérica superior. La emergencia del tronco celíaco se observa filiforme alcanzando aproximadamente 4 mm de diámetro. Se observa buen contraste hacia distal. La arteria renal izquierda emerge desde el falso lumen, observándose discreta hipoperfusión de este riñón, con realce menor que el contralateral. No se observa colecciones líquidas en mediastino. No se observa derrame pleural. No se observa derrame pericárdico. Pectus excavatum comprimiendo las cámaras cardíacas. Escoliosis dorsal severa con fijadores metálicos posteriores.